TC DE TÓRAX

DESCRIPCIÓN DE HALLAZGOS:
Vía aérea principal permeable. No se observa imágenes de condensación ni nódulos sospechosos. Corazón de tamaño normal. Superficies pleurales y pericardio sin alteraciones. Grandes vasos mediastínicos de trayecto y calibre conservado. No se observa adenopatías mediastínicas, hiliares ni axilares. Esqueleto torácico sin lesiones traumáticas ni destructivas. Reservorio de quimioterapia subcutáneo en la región pectoral izquierda, con extremo distal de su catéter en aurícula derecha.

IMPRESIÓN DIAGNÓSTICA:
Sin evidencia de diseminación torácica.